INFORME DE TC DE TÓRAX
ANTECEDENTES: Bronquiolitis obliterante. Enfermedad de injerto versus huésped. Trasplante de médula ósea el año 2000. Se compara con tomografía del año 2016
DESCRIPCIÓN DE HALLAZGOS: Tráquea y bronquios permeables. Persiste un tenue patrón de atenuación en mosaico bilateral que se acentúa en los cortes en espiración, de similares características a lo observado en estudio previo. Algunos focos de vidrio esmerilado y condensación se ha resuelto y han aparecido otros opacidades de relleno alveolar, preferentemente peribronquiales, algunas de morfología nodular, mayores en la regiones medias y superiores. El nódulo del lóbulo superior derecho persiste sin variaciones significativas, mide 11 mm. Leve derrame pleural izquierdo. Aorta y arteria pulmonar de calibre conservado. Corazón de tamaño normal. No se observan adenopatías mediastínicas o hiliares. Estructura ósea sin lesiones destructivas o infiltrativas.
IMPRESIÓN: Hallazgos compatibles con bronquiolitis obliterante. Focos de condensación pulmonar bilaterales, que plantean el diagnóstico de un compromiso infeccioso y eventualmente una neumonía organizada. Nódulo pulmonar derecho sin cambios significativos. Leve derrame pleural izquierdo.